TC de tórax
Hallazgos: Traquea y bronquios principales permeables y de calibre conservado. En el lóbulo superior derecho se observan escasas imágenes de densidad en vidrio esmerilado de distribución peribronquial en el segmento apical del lóbulo superior. En el resto del parénquima pulmonar no se observan alteraciones. Superficies pleurales normales. Grandes de configuración y calibre conservado. Corazón de tamaño normal. No se observan linfonodos hiliares o mediastínicos aumentados de tamaño. Esófago sin alteraciones. Glándulas suprarrenales normales. Planos óseos musculares y adiposos de aspecto tomográfico normal.
Impresión: Discretos cambios de aspecto inflamatorio en lóbulo superior derecho, inespecíficos.